TC de tórax
Descripción de hallazgos: Tráquea y bronquios principales permeables. En el segmento apical del lóbulo superior derecho se observa un nódulo sólido de contorno espiculado, de 27 x 21 mm, con pequeñas calcificaciones centrales y que realza con el medio de contraste. Nódulos sólidos de hasta 5 mm, uno en la língula. (Imagen 220), otro en el segmento basal lateral del lóbulo inferir izquierdo (imagen 195) y segmento superior del lóbulo inferior derecho.(Imagen 136). Linfonodos mediastínicos de tamaño y características conservadas. No se observa derrame pleural. Corazón de tamaño normal, pericardio fino. Grandes vasos mediastínicos permeables y de diámetro normal. Escasas placas de ateroma parcialmente calcificadas aórticas. Nódulos tiroideos bilaterales.
Impresión diagnóstica: Nodulo pulmonar en lóbulo superior derecho, de aspecto neoplásico. Nódulos pulmonares subcentimétricos, inespecíficos. Ateromatosis aórtica. Nódulos tiroideos.